Informe de TC de tórax
Descripción de hallazgos: Arbol traqueobronquial principal permeable (lobectomía inferior izquierda). Enfisema pulmonar de predominio centrolobulillar. Las alteraciones descritas previamente en ambos lóbulos superiores persisten sin cambios. Pequeños nodulos pulmonares sin variaciones de tamaño con respecto a examen previo. Ha desaparecido el derrame pleural izquierdo. Clips quirúrgicos hiliares izquierdos. Linfonodo paratraqueal izquierdo de 12 mm de diámetro en el eje corto (ha aumentado de tamaño con respecto a examen previo). Corazón de tamaño normal. Cambios postquirurgicos en la parrilla costal izquierda.
Impresión: Ha desaparecido el derrame pleural izquierdo. Aumento de tamaño de un linfonodo mediastinico paratraqueal izquierdo. Pequeños nodulos pulmonares estables en tamaño.